TC de tórax

Hallazgos:
Árbol traqueo bronquial principal permeable. Banda pleuropulmonar en segmento medial del lóbulo medio. No se observan otros focos de condensación. No se observan nódulos pulmonares sospechosos. Grandes vasos mediastínicos de trayecto y calibre normales. Calcificaciones en arco aórtico, arteria subclavia izquierda y aorta abdominal. Catéter venoso central que ingresa por vena subclavia derecha, con extremo distal en vena cava superior. Catéter de quimioterapia con reservorio en región pectoral y extremo distal en vena cava superior. Superficies pleurales y pericardio sin alteraciones. Linfonodo axilar izquierdo de 7 mm y otro derecho de 6 mm, sin cambios de tamaño con respecto a estudio previo. Linfonodo paracardíaco derecho se mantiene de 5 mm. No se observan linfonodos mediastínicos aumentados de tamaño. Algunos cambios degenerativos de la columna dorsal, no se observan lesiones destructivas. Se observan dos quistes hepáticos redondeados, el mayor de 27 mm. Nódulo mamario derecho sin cambios de tamaño. Hernia hiatal.

Impresión:
Linfonodos en control sin cambios de tamaño. Nódulo mamario derecho sin cambios de tamaño Ateromatosis aortica. Quistes hepáticos.